INFORME DE TC DE TÓRAX

HALLAZGOS:
Árbol traqueo-bronquial principal permeable. No se observa focos de condensación ni nódulos. Resolución de las opacidades en vidrio esmerilado y de relleno alveolar visualizadas previamente del pulmón derecho. Leve enfisema paraseptal de predominio en lóbulos superiores. Superficies pleurales sin alteraciones. Corazón de tamaño normal. No se observa derrame pericárdico. Grandes vasos mediastínicos de calibre y trayecto normales. No se identifica adenopatías mediastínicas ni hiliares. No se observa lesiones óseas traumáticas ni destructivas. Cambios degenerativos de la columna cervical baja. Espondilosis dorsal y rectificación de la cifosis dorsal. Reservorio de quimioterapia en región pectoral derecha cuyo trayecto presenta un loop que transcurre entre el plano cutáneo y muscular, con extremo distal vena cava superior.

IMPRESIÓN:
Estudio sin evidencia de diseminación intratorácica de primario conocido. Resolución de las opacidades pulmonares derechas, concordante con etiología inflamatoria. Leve enfisema pulmonar.